Informe de TC de tórax
Hallazgos: Árbol traqueo-bronquial principal permeable. Divertículo traqueal derecho sin significado patológico. Pulmones adecuadamente insuflados, sin imágenes de condensación. Pequeñas opacidades cisurales inferiores a 3 mm (imagen 152, 169) con características de linfonodos típicos. Superficies pleurales y pericardio sin alteraciones. Corazón de tamaño normal. Grandes vasos mediastínicos de trayecto y calibre normales. El tronco de la arteria pulmonar mide 30 mm. Leve ateromatosis calcificada aortica. No se observan linfonodos mediastínicos aumentados de tamaño. Esqueleto torácico sin lesiones traumáticas ni infiltrativas evidentes. Espondilosis dorsal. Dilatación leve del esófago torácico con contenido hidroaéreo.
Impresión: Sin evidencia de diseminación torácica. Leve ateromatosis aortica